Hallazgos:
Árbol traqueo-bronquial principal permeable. Persiste el patrón difuso reticular fino irregular, asociado a engrosamiento septal y a la presencia de micronódulos y nódulos, algunos han aumentado de tamaño y otros ha disminuido, con variaciones que no superan los 2 mm. Sin embargo, el nódulo de mayor tamaño ubicado en el segmento lingular del lóbulo superior izquierdo aumentado de densidad y mide 19 x 17 mm (previamente medía 16 x 15 mm). Imagen quística de 6 mm en el segmento posterior del LSD, sin cambios. Superficies pleurales y pericardio sin alteraciones. Corazón aumentado de tamaño, a expensas de la aurícula izquierda. Grandes vasos mediastínicos de trayecto y calibre normales. No se observan linfonodos mediastínicos aumentados de tamaño. Esqueleto torácico sin lesiones traumáticas ni infiltrativas evidentes. Reservorio de quimioterapia en región pectoral izquierda con catéter con extremo distal en vena subclavia izquierda.

Impresión diagnóstica:
Aumento de tamaño del nódulo pulmonar lingular. Resto del examen sin cambios significativos.